Tomografía computada de tórax
Hallazgos: Examen técnicamente adecuado, con buena opacificación de la arteria pulmonar y sus ramas. No se observan defectos de llene en el árbol arterial pulmonar compatibles con trombos. Tronco de la arteria pulmonar de 20 mm de diámetro. Relación VD/VI menor a 1. Grandes vasos mediastínicos sin alteraciones. Se observan algunas placas de ateroma parcialmente calcificadas intraparietales. Calcificaciones valvulares aórticas y en arterias coronarias. Árbol traqueobronquial principal permeable. No se observan focos de condensación. Se observan pequeños nódulos pulmonares bilaterales de hasta 2 mm, sin cambios significativos con respecto a examen previo. No se observa derrame pleural ni neumotórax. Corazón de tamaño normal. No se observa derrame pericárdico. Se observa stent esofágico cuyo extremo proximal se sitúa a nivel del tercio distal del esófago y su tercio distal a nivel del fondo gástrico. Engrosamiento parietal circunferencial de aspecto neoplásico a nivel del esófago distal y de región cardial, sin variaciones significativas. Persisten linfonodos mediastínicos paratraqueales inferiores izquierdos de hasta 10 mm. Nódulo tiroídeo derecho de 9 mm sin cambios significativos. Fractura costal de aspecto antiguo del séptimo arco costal posterior izquierdo.
Impresión diagnóstica: Examen sin signos actuales de tromboembolismo pulmonar. Engrosamiento parietal de aspecto neoplásico de esófago distal, con presencia de Stent de acuerdo a lo descrito, sin cambios significativos con respecto a examen previo. Pequeños nódulos pulmonares bilaterales de naturaleza indeterminada. Ateromatosis cálcica aórtica y de arterias coronarias. Nódulo tiroídeo derecho.